INFORME DE TC DE TÓRAX
HALLAZGOS: Tráquea y bronquios fuentes permeables. Grandes vasos de calibre y trayecto conservado. Pulmones bien insuflados, sin condensaciones. Persisten tenues opacidades en vidrio esmerilado que han disminuido en densidad al comparar con estudio anterior. En particular no se observa nódulo en lóbulo inferior derecho, observado en estudios previos No observo linfonodos aumentados de tamaño. No se observa derrame pleural ni neumotórax. Corazón de tamaño conservado. En ventana ósea no observo lesiones.
IMPRESIÓN DIAGNÓSTICA: Disminución de la densidad de los focos en vidrio esmerilado visibles en estudio previo. El nódulo descrito en exámenes previos no se observa en este control.